Informe de TC de tórax

Hallazgos:
Tráquea y bronquios principales permeables. Leve engrosamiento bronquial bilateral. No se observan focos de condensación ni nódulos mayores de 5 mm. Superficies pleurales sin engrosamientos o derrame. Aorta torácica y arteria pulmonar de calibre conservado. Corazón de tamaño normal. No se observan adenopatías hiliares o mediastínicas. Linfonodos cervicales inferiores y axilares normales. Estructura ósea sin lesiones destructivas o infiltrativas.

Impresión:
Examen sin hallazgos significativos.